INFORME DE TC DE TÓRAX
HALLAZGOS: Árbol traqueobronquial principal permeable. Persiste el engrosamiento difuso de las paredes bronquiales. Pulmones hipoinsuflados, con leve aumento de la panalización periférica de predominio basal bilateral. Quistes aéreos bilaterales derechos. Focos de condensación en segmentos basales de ambos lóbulos inferiores. No se observan nódulos mayores a 6 mm. No observo derrame pleural, derrame pericárdico ni neumotórax. Corazón de tamaño normal. Grandes vasos mediastínicos de calibre conservado. Adenopatías subcarinales. Esqueleto torácico sin alteraciones. Vesícula moderadamente distendida, con múltiples cálculos calcificados. Hernia hiatal por deslizamiento que mide 40 mm de largo.
IMPRESIÓN: Signos de enfermedad pulmonar difusa. de patrón inconsistente con UIP, de leve mayor extensión que en estudio previo. Focos de condesación basales inflamatorios - infecciosos. Adenopatía mediastínica, reactiva. Hernia hiatal sin signos de omplicación. Colelitiasis.